Informe de TC de tórax
Descripción de hallazgos: Adecuado contraste de arteria pulmonar y ramas principales. Defecto de llene y dilatación que compromete las ramas segmentarias y subsegmentarias apicales del lóbulo superior derecho y las ramas segmentarias y subsegmentarias del lóbulo inferior izquierdo compatible con trombos. El tronco de la arteria pulmonar mide 28 mm. Corazón aumentado de tamaño con crecimiento del ventrículo izquierdo y una relación VD - VI menor de I. Imagen hipodensa apical en el lumen del ventrículo izquierdo, sugerente de trombo. calcificaciones en arterias coronarias. Aorta torácica de calibre conservado, con algunas placas de ateroma parietales parcialmente calcificadas. Linfonodos cervicales inferiores derechos, mediastinicos paratraqueales superiores e inferiores bilaterales, hiliares derechos y subcarinales levemente aumentados de tamaño. Vía aérea principal permeable. Condensación de gran parte del lóbulo inferior izquierdo, de aspecto heterogéneo, con escaso realce y áreas radiolucidas hacia su aspecto lateral. Leve derrame pleural izquierdo. Algunas opacidades pulmonares derechas, periférica en vidrio esmerilado de predominio en el lóbulo inferior. Imagen quística de 7 mm en el segmento basal, lateral del lóbulo inferior derecho. Desarrollo de circulación colateral venosa en el hemitorax superior derecho.
Impresión diagnóstica: Tromboembolismo pulmonar bilateral sin signos de sobrecarga ventricular derecha. Foco de condensación en el lóbulo inferior izquierdo, según lo descrito, compatible con infarto pulmonar. Opacidades pulmonares derechas, en vidrio esmerilado que pudieran corresponder a infarto y/o hemorragia pulmonar. Leve derrame pleural izquierdo. Cardiomegalia con dilatación del ventrículo izquierdo. Trombo apical del VI. Ateromatosis cálcica aórtica y de arterias coronarias. Linfonodos cervicales inferiores, mediastínicos e hiliares aumentados de tamaño.